TC de tórax

Descripción de hallazgos:
Artefacto por movimiento respiratorio. Árbol traqueo-bronquial principal permeable. Secreciones traqueales. Pequeñas bronquiectasias en el segmento apical del lóbulo superior derecho, asociadas a contenido endobronquial calcificado y retracción pleural adyacente. Pulmones sin imágenes de condensación ni nódulos sospechosos. Pequeña opacidad nodular con dilatación bronquiolar en el segmento apical del lóbulo superior derecho (imagen 46). Atelectasia cicatricial parcial del lóbulo superior izquierdo. Enfisema pulmonar en lóbulos superiores, principalmente izquierda. No se observa derrame pleural. Corazón de tamaño aumentado en forma global, pericardio sin alteraciones. Calcificaciones del anillo mitral y de arterias coronarias. Aorta ascendente mide 42 mm. Tronco de la arteria pulmonar dilatado hasta 47 mm. Arco aórtico y aorta descendente con calcificaciones parietales. Desarrollo de circulación venosa colateral en la pared torácica superior, mayor a derecha. No se observan linfonodos mediastínicos aumentados de tamaño. Esqueleto torácico sin lesiones infiltrativas evidentes. Fracturas en proceso de consolidación en arcos costales anteriores desde la 4º a 9º costilla izquierda y de la 5º a 7º costilla derecha. Marcapasos en región pectoral superior izquierda, cable continuo con electrodo en ventrículo derecho.

Impresión:
Atelectasia cicatricial parcial del lóbulo superior izquierdo y cambios de aspecto secuelar apicales pulmonares derechos. Enfisema pulmonar. Cardiomegalia. Signos de hipertensión pulmonar. Ateromatosis aortocoronaria. Dilatación de aorta ascendente. Colaterales venosas en pared torácica superior. Fracturas costales bilaterales.